TC de tórax
Hallazgos: Árbol tráqueo-bronquial principal permeable. Grandes vasos mediastínicos de trayecto y calibre normal. Como variante anatómica se observa origen de arteria carótida común izquierda desde tronco braquiocefálico derecho. Pulmones bien insuflados, sin imágenes de condensación. Nódulo de 4 mm paracisural en lóbulo medio, de aspecto indeterminado. No se observa derrame pleural. No se observa linfonodos mediastínicos aumentados de tamaño. Corazón de tamaño normal.
Impresión diagnóstica: Nódulo pulmonar de aspecto indeterminado en el lóbulo medio.